Tomografía computada de tórax

Hallazgos:
Vía aérea central permeable. Linfonodos mediastínicos e hiliares aumentados de tamaño, particularmente en la región subcarinal e hiliar derecha. En la región hiliar derecha son más numerosos y confluentes y rodean las estructuras bronquiales y vasculares. Con contraste presentan captación homogénea, sin evidencias de focos de necrosis. El parénquima pulmonar adyacente al hilio derecho tiene aumento de densidad en vidrio esmerilado, moderado engrosamiento del intersticio axial y de septos interlobulillares, mayor en el lóbulo inferior. Fenómenos atelectásicos en los lóbulos inferiores. Leve enfisema paraseptal apical bilateral. Tenue patrón nodular bilateral centrolobulillar, mayor en los lóbulos superiores. Derrame pleural laminar derecho. No se observa neumotórax. Grandes vasos mediastínicos de calibre conservado. Corazón de tamaño normal.

Impresión:
Adenopatías hiliares derechas y mediastínicas. Considerar en los diagnósticos diferenciales infección por mycobacterias. Una enfermedad linfoproliferativa parece menos probable. Enfisema pulmonar leve. Signos de edema intersticial pulmonar derecho. Derrame pleural laminar derecho.